TOMOGRAFÍA COMPUTADA DE TÓRAX
DESCRIPCIÓN DE HALLAZGOS: Campos pulmonares disminuidos de volumen, tráquea y vía aérea central permeable, se confirma compromiso pulmonar difuso caracterizado por panalización cortical más bien escasa a nivel de ambos senos costofrénicos, patrón reticular fino de distribución tanto peribronquial como cortical, y áreas de aumento de la densidad en vidrio esmerilado asociadas, hay bronquiectasias y bronquioelectasias por tracción de similar distribución al compromiso reticular descrito. Algunos quistes pulmones hacia los lóbulos inferiores. Aorta torácica de calibre normal, con moderada calcificación del arco. Arteria pulmonar de calibre en límite alto, 30 mm. Corazón de tamaño normal. Derrame pericárdico laminar. No observo derrame pleural. Adenopatías mediastínicas paratraqueales inferiores y aorto-pulmonares.
IMPRESIÓN: Enfermedad pulmonar difusa con elementos de fibrosis. El patrón puede corresponder tanto a NSIP fibrosa como UIP.